Informe de TC de tórax

Descripción de hallazgos:
Se logra adecuado contraste a nivel de arteria pulmonar y ramas segmentarias. No se observan defectos de llene sugerentes de trombos. Arteria pulmonar a nivel de la bifurcación de calibre normal, el tronco de la arteria pulmonar mide 24 mm. Cámaras cardiacas de tamaño normal, sin desviación de septo y con relación VD/VI menor a 1. Leve cantidad de líquido pericárdico. Árbol tráqueo-bronquial principal permeable. Grandes vasos mediastínicos de trayecto y calibre normal. Pulmones bien insuflados, sin imágenes de condensación ni nódulos. No se observa derrame pleural. Adenopatías mediastínicas superiores, para-aórticas, paratraqueales, en ventana aortopulmonar periesofágicas, infracarinales e hiliares bilaterales simétricas, la mayor de hasta 30 mm. subcarinal que realzan en forma homogénea con el uso de contraste EV. Rodean las estructuras broncovasculares sin invasión definida.

Impresión:
Examen sin evidencias de tromboembolismo pulmonar. Adenopatías mediastínicas e hiliares bilaterales que plantean el diagnóstico diferencial entre sarcoidosis y enfermedad linfoproliferativa.